TC de tórax

Hallazgos:
Se obtuvo adecuada representación del territorio arterial pulmonar con inyección de contraste endovenoso. El tronco de la arteria pulmonar de calibre normal. No hay defectos de llene hasta el nivel subsegmentario. No hay dilatación de las arterias bronquiales. Parénquima pulmonar de densidad homogénea, fenómenos atelectásicos posiblemente hipoventilatorios en las bases pulmonares. No hay derrame pleural. Aorta torácica de calibre normal. Corazón de tamaño conservado. No hay alteraciones pericárdicas.

Impresión diagnóstica:
Sin evidencias de trombo embolismo pulmonar actual.